TC DE TÓRAX
HALLAZGOS: Árbol traqueo-bronquial principal permeable. No se observa focos de condensación. Persisten las bandas densas residuales en el segmento lateral del lóbulo medio y língula, y densidades lineales irregulares periféricas bilaterales, sin cambios. Bronquiectasias cilíndricas pequeñas en lóbulo medio, língula y lóbulos inferiores, algunas con impactación mucosa bronquial. Atelectasia cicatricial parcial de la língula. Atelectasia parcial en la língula de leve menor cuantía que en estudio previo. Persiste el nódulo sólido de 7 mm en el lóbulo medio, sin cambios (imagen 162). No han aparecido nuevos nódulos sospechosos. Superficies pleurales y pericardio sin alteraciones. Corazón de tamaño normal. Grandes vasos mediastínicos de trayecto y calibre normales. Ateromatosis aórtica y del tronco braquiocefálico. No se observan linfonodos mediastínicos aumentados de tamaño. Esqueleto torácico sin lesiones traumáticas ni infiltrativas evidentes. Cambios degenerativos a nivel de columna dorsal.
IMPRESIÓN DIAGNÓSTICA: Control de nódulo pulmonar derecho, sin cambios respecto a estudio previo. Pequeñas opacidades lineales y algunas dilataciones bronquiectásicas, sin cambios significativos.